TC de tórax
Descripción de hallazgos: Examen técnicamente adecuado, con buena opacificación de la arteria pulmonar y sus ramas. No se observan defectos de llene en el árbol arterial pulmonar compatibles con trombos. Tronco de la arteria pulmonar de 28 mm de diámetro. Corazón levemente aumentado de tamaño, pero con cámaras cardiacas con relación VD/VI < 1. No se observa derrame pericárdico. Grandes vasos mediastínicos sin alteraciones. Árbol traqueo-bronquial principal permeable. Destaca una extensa condensación con broncograma aéreo, comprometiendo todos los segmentos del lóbulo superior derecho, pero principalmente el segmento posterior, además del segmentos superior del lóbulo inferior derecho. No se observa nódulos mayores a 4 mm. Escaso enfisema paraseptal apical bilateral. Atelectasias subsegmentarias bibasales. Linfonodos para traqueales superiores e inferiores bilaterales, subcarinales, apar aorticos y subaorticos aumentados de tamaño, el mayor de hasta 15 mm para traqueal derecho. Adenopatías hiliares derechas de 15 mm. No se observa derrame pleural. Esqueleto torácico sin lesiones traumáticas ni infiltrativas evidentes.
Impresión: Examen sin evidencias de tromboembolismo pulmonar. Condensación del lóbulo superior derecho y del segmento superior del lóbulo inferior ipsilateral. Adenopatías hiliares derechas y mediastinicas bilaterales descritas. Enfisema paraseptal apical bilateral. Cardiomegalia leve..